TC de tórax
Hallazgos: Examen limitado por artefacto de movimiento respiratorio y cardiaco, con suficiente atenuación del contraste a nivel del tronco de la arteria pulmonar. No se observan defectos de llenado en ramas de la arteria pulmonar o de sus ramas segmentarias. El tronco de la arteria pulmonar mide 17 mm. El corazón es de tamaño normal. La relación VD/VI menor a 1. Calcificaciones en arterias coronarias. Restantes vasos mediastínicos de tamaño normal, con calcificaciones parietales de la aorta No se observan linfonodos mediastínicos mayores a 10 mm de diámetro menor. Superficies pleurales y pericárdicas sin alteraciones. Vía aérea principal permeable. Bandas atelectásicas bibasales. No se observan imágenes de condensación, nódulos pulmonares mayores a 4 mm ni derrame pleural. Mínimo enfisema pulmonar paraseptal y centrolobulillar. Esqueleto torácico sin alteraciones destructivas. Calcificación de 6 mm en las partes blandas perihumerales derechas.
Impresión diagnóstica: Examen sin evidencias de tromboembolía pulmonar Mínimo enfisema pulmonar. Ateromatosis aortocoronaria.